Hallazgos: Se logra adecuado contraste a nivel de arteria pulmonar y ramas segmentarias. Artefacto de movimiento respiratorio. No se observan defectos de llene sugerentes de trombos. Arteria pulmonar a nivel de la bifurcación de calibre normal, mide 21 mm. de diámetro a este nivel. Cámaras cardiacas de tamaño normal, sin desviación de septo y con relación VD/VI menor a 1. Tráquea y bronquios principales permeable. Grandes vasos mediastínicos de trayecto y calibre normal. Pulmones poco insuflados, sin nódulos. Extensa condensación - atelectasia de la base pulmonar derecha y de gran parte del pulmón izquierdo, solo respetando parte de la porción anterior del segmento apicoposterior, asociada a derrame pleural masivo a izquierda y moderado a derecha. No se observa linfonodos mediastínicos aumentados de tamaño. Nódulo tiroideo derecho. Ascitis moderada. Gas en espacio extratecal raquideo, puede corresponder a cambios post procedimiento.
Impresión diagnóstica: Examen negativo para tromboembolismo pulmonar. Extensa condensación - atelectasia de la base pulmonar derecha y de gran parte del pulmón izquierdo, asociada a derrame pleural masivo a izquierda y moderado a derecha. Nódulo tiroideo derecho.